Informe de TC de tórax

Hallazgos:
Examen técnicamente adecuado, con buena opacificación de la arteria pulmonar y sus ramas. No se observan defectos de llene en el árbol arterial pulmonar compatibles con trombos. Tronco de la arteria pulmonar de 25 mm de diámetro. Cámaras cardiacas de tamaño conservado, con relación VD/VI < 1. Placas de ateroma parcialmente calcificadas en aorta. Calcificaciones en arterias coronarias y en el anillo mitral. Numerosos nódulos y masas pulmonares de distribución aleatoria en todos los segmentos pulmonares, confluentes en el hilio derecho y en los segmentos apical y posterior del lóbulo superior derecho de similar tamaño que en examen previo. No se aprecia invasión evidente de los grandes vasos mediastínicos. Tráquea y bronquios principales permeables con similar diminución de calibre de bronquios lobares y segmentarios del hilio derecho. No se observan focos de condensación ni derrame pleural. Múltiples adenopatías cervicales y mediastínicas, sin cambios significativos. Lesión escapular izquierda, compromiso de partes blandas, sin variaciones.

Impresión diagnóstica:
Examen sin evidencias de tromboembolismo pulmonar. Nódulos y masas pulmonares bilaterales, compatibles con metástasis, sin cambios significativos. Ateromatosis aortocoronaria. Resto sin modificaciones significativas.